Tomografía computada de tórax

Descripción de hallazgos:
Examen con moderado artefacto de movimiento. Adecuada opacificación de la arteria pulmonar y sus ramas. En estas condiciones impresiona dudoso defecto de llene central en la arteria para el segmento basal lateral del lobulo inferior izquierdo, sugerente de trombosis. No se observan otros defectos de llene en el árbol arterial pulmonar compatibles con trombos. Tronco de la arteria pulmonar de 29 mm de diámetro. Dilatación leve del ventrículo derecho, mide 48 mm, con relación VD/VI mayor a 1. Grandes vasos mediastínicos sin alteraciones. Placas de ateroma calcificadas aorto-coronarias y de vasos supraaórticos. No se observan linfonodos mediastínicos aumentados de tamaño. Moderado derrame pleural derecho y laminar a izquierda, asociada a atelectasia pasiva parcial del lóbulo inferior derecho. Árbol traqueo-bronquial principal permeable. No se observan imágenes imágenes de condensación. Cambios degenerativos de columna dorsal. Esqueleto torácico sin lesions traumáticas ni sustitutivas.

Impresión:
Estudio limitado por condiciones descritas, en este contexto impresiona dudoso tromboembolismo pulmonar subsegmentario izquierdo inferior basal lateral . Algunos signos de sobrecarga ventricular derecha. Ateromatosis aorto-coronaria y de vasos supraaórticos. Moderado derrame pleural derecho y laminar izquierdo asociada a atelectasia pasiva parcial del lóbulo inferior derecho.